TC de tórax
Hallazgos: Árbol traqueo-bronquial principal permeable. No se identifica focos de condensación. Pequeños nódulos pulmonares de 3 mm en el segmento apical del LSD (imagen 114) y el segmento basal lateral del lóbulo inferior izquierdo (imagen 341), sin cambios. No han aparecido nuevos nódulos. Superficies pleurales y pericardio sin alteraciones. Corazón de tamaño normal. Grandes vasos mediastínicos de trayecto y calibre normales. No se observa linfonodos mediastínicos aumentados de tamaño. Esqueleto torácico sin lesiones traumáticas ni infiltrativas evidentes.
Impresión diagnóstica: Pequeños nódulos pulmonares izquierdos, sin cambios respecto a estudio previo.